TC DE TÓRAX
HALLAZGOS: Árbol tráqueo-bronquial principal permeable. Grandes vasos mediastínicos de trayecto y calibre normal. Calcificaciones parietales aorticas. Escaso enfisema centrolobulillar. Nódulo de 3 mm en el segmento anterior del LSD, sin cambios. No se observa derrame pleural. No se observa linfonodos mediastínicos aumentados de tamaño. Corazón de tamaño normal. Calcificación de arterias coronarias. Puentes coronarios. Esternotomia media en vias de consolidación , con asas de alambre continuas.
IMPRESIÓN DIAGNÓSTICA: Pequeño nódulo pulmonar de naturaleza indeterminada, sin cambios.